Tomografía computada de tórax

Descripción de hallazgos:
Árbol tráqueo-bronquial principal permeable. Remanente de tejido timico en mediastino anterior. Grandes vasos mediastínicos de trayecto y calibre normal. Catéter en vena cava superior. Pulmones bien insuflados, sin sombras de condensación. Nódulo de 4 mm en el lobulo superior izquierdo. No se observa derrame pleural. No se observa linfonodos mediastínicos aumentados de tamaño. Corazón de tamaño normal.

Impresión:
Pequeño nódulo pulmonar de naturaleza indeterminada.